Hallazgos: Se logra adecuado contraste a nivel de arteria pulmonar y sus ramas segmentarias. No se identifican defectos de llene endoluminales compatibles con trombos. Arteria pulmonar de calibre normal, mide hasta 21 mm de diámetro máximo. La relación ventrículo derecho - ventrículo izquierdo es menor a 1 y no se observa desviación del tabique interventricular hacia la izquierda. Aorta toráxica, troncos arteriales supra aorticos y arteria pulmonar de calibre normales y permeables. Corazón de tamaño normal, sin derrame pericardico. Árbol tráqueo-bronquial principal de calibre normal y permeable. Pulmones bien insuflados, sin condensación. Nódulo subpleural de 3 mm en el segmento posterior del lóbulo superior derecho, de aspecto inespecífico. AdenopatíaS hiliares de 12 mm bajo el bronquio del lóbulo inferior izquierdo, y de 8 mm sobre bronquio intermedio derecho, no calcificadas. No hay derrame pleural ni neumotórax. Ateromatosis calcica de aorta.
Impresión: Examen sin evidencias de tromboembolismo pulmonar. Adenopatias hiliares. Ateromatosis calcica de aorta.